INFORME DE TC DE TÓRAX

ANTECEDENTES:
Dorsalgia estudio, TBC pulmonar tratada, no se cuenta con exámenes previos.

HALLAZGOS:
Tráquea y bronquios principales permeables. Leve dilatación bronquial cilíndrica en lóbulos superiores y lóbulo inferior derecho. No se observa focos de condensación ni nódulos pulmonares de carácter sospechoso. Banda parenquimatosa retráctil asociada a nódulos calcificados en el segmento apicoposterior del lóbulo superior izquierdo, de aspecto secuelar. Esto se acompaña de tenue patrón de atenuación en mosaico en el lóbulo superior izquierdo, con menor número de estructuras vasculares en las áreas de menor densidad. Nódulos calcificados pulmonares bilaterales, benignos. Bandas atelectásicas bibasales. No se observa derrame pleural ni nódulos pleurales. Grandes vasos mediastínicos permeables y de calibre normal. Corazón de tamaño normal. Pequeña calcificación en arteria coronaria DA. No se observa adenopatías. No se observa lesiones óseas destructivas. Lesión focal hipovascular homogénea hepática en segmentos VI-VII, de 36 mm, que puede corresponder a hemangioma.

IMPRESIÓN:
Pequeñas bronquiectasias bilaterales. Cambios de aspecto secuelar tuberculoso pulmonares. Ateromatosis coronaria.